TC DE TÓRAX
DESCRIPCIÓN DE HALLAZGOS: Área de tenue aumento de la densidad vidrio esmerilado del segmento apical posterior del lóbulo superior izquierdo, sin cambios. Trazas de enfisema. Nódulo sólido delimitado de 5 mm en lóbulo superior derecho (imagen 128). Tenue fibrosis posicional adyacente a hernia hiatal en la región medial del lóbulo inferior derecho. Las opacidades pulmonares descritas no ha variado y no observo nuevas opacidades pulmonares. Hernia hiatal que contiene fundus gástrico. No hay adenopatías mediastínicas. Moderada calcificación ateromatosa de aorta torácica. No hay alteración de la pleura, ni el pericardio.
IMPRESIÓN: Mínimo enfisema. Vidrio esmerilado focal en lóbulo superior izquierdo, que no ha variado. Nódulo pulmonar de naturaleza indeterminada, estable. Hernia hiatal. Ateromatosis de aorta torácica.